Tomografía computada de tórax

Hallazgos:
Opacidad de aspecto cicatricial en ambos apices pulmonares. Dilatación bronquial en el segmento posterior del lóbulo superior derecho con pequeñas imágenes nodulares que impresionan corresponder a impactación mucosa de la vía aérea distal. Bronquiectasias cilíndricas en el lóbulo medio, algunas de ellas ocupadas por secreciones. Leve condensación subpleural posterior basal bilateral. No se observa derrame pleural. Grandes vasos de configuración y calibre conservado. Corazón de tamaño normal. No se observan linfonodos hiliares o mediastínicos aumentados de tamaño. Glándulas suprarrenales normales.

Impresión:
Bronquiectasias en el lóbulo superior derecho y lóbulo medio. Leve condensación subpleural basal posterior bilateral inespecífica que impresiona atelectásica